TC de tórax

Descripción de hallazgos:
Tráquea y vía aérea principal permeables. No se observa focos de condensación. Nódulo de 3 mm en el segmento anterior del lóbulo superior izquierdo, de 3 mm en segmento lingular superior y de 2 mm en segmento lingular inferior., sin cambios. Nódulos subpleurales y paracisurales bilaterales de hasta 4 mm, sin variaciones. Corazón de tamaño normal. No se observan linfonodos mediastínicos aumentados de tamaño. Grandes vasos mediastinicos de calibre y trayecto normales. Catéter subclavio izquierdo con extremo en vena cava superior.

Impresión:
Control de nódulos pulmonares bilaterales, sin cambios respecto a examen previo.